TC de tórax
Descripción de hallazgos: Árbol traqueo-bronquial principal permeable. Pequeños nódulos pulmonares, de aspecto benigno, en segmentos lateral del LM y lingular superior, de menor tamaño que estudio previo. Bandas atelectásicas subsegmentarias en LSD, y ambos lóbulos inferiores. Superficies pleurales y pericardio sin alteraciones. Corazón de tamaño normal. Grandes vasos mediastínicos de trayecto y calibre normales. El tronco de la arteria pulmonar mide 22mm y la aorta ascendente mide 33 mm. Calcificaciones parietales en aorta y arteria subclavia izquierda. No se observan linfonodos mediastínicos mayores a 10 mm. Esqueleto torácico sin lesiones destructivas.
Impresión: Bandas atelectásicas basales. Ateromatosis aórtica.